Tomografía computada de tórax
Hallazgos: Examen técnicamente adecuado, con buena opacificación de la arteria pulmonar y sus ramas. No se observan defectos de llene en el árbol arterial pulmonar compatibles con trombos. Tronco de la arteria pulmonar de 19 mm de diámetro. Cámaras cardiacas de tamaño conservado, con relación VD/VI < 1. Grandes vasos mediastínicos sin alteraciones. No se observan linfonodos mediastínicos aumentados de tamaño. Superficies pleurales y pericardio sin alteraciones. Árbol traqueo-bronquial principal permeable. Opacidades reticulares lineales irregulares periféricas de predominio basal bilateral, de similar cuantía en estudio previo. Algunas opacidades en vidrio esmerilado bilaterales también mayores en ambas bases, de discreta mayor cuantía que en estudio previo. No se identifica panalización. No han aparecido imágenes de condensación ni nódulos. Fractura del aspecto anterior de la tercera, cuarta y quinta costilla derecha con signos de consolidación en evolución. Resto del estudio sin nuevos hallazgos de relevancia que consignar.
Impresión diagnóstica: Examen sin evidencias de tromboembolismo pulmonar. Enfermedad pulmonar intersticial con aumento de opacidades en vidrio esmerilado lo que puede estar en el contexto de un cuadro inflamatorio-infeccioso.